Hallazgos: Árbol traqueo-bronquial principal permeable. Pulmones hipo insuflados. No se observa focos de condensación ni nódulos sospechosos. Superficies pleurales y del pericardio sin alteraciones. Corazón de tamaño normal. Grandes vasos mediastínicos de calibre conservado. No se observan linfonodos mediastínicos mayores de 10 mm. En el esqueleto torácico no se observan lesiones traumáticas ni destructivas.
Impresión diagnóstica: Examen sin hallazgos patológicos significativos.